Tomografía computada de tórax
Hallazgos: Arbol traqueo bronquial principal permeable. Enfisema centro lobulillar y paraseptal de predominio en ambos lóbulos superiores. Opacidades subpleurales, retráctiles, de aspecto secuelar en ambos vértices pulmonares, sin cambios respecto a examen previo. Cambios cicatriciales post quirúrgicos en el lóbulo superior derecho. Múltiples nódulos pulmonares bilaterales, estables respecto a examen previo asociada a una opacidad plana de 13 mm de aspecto benigno. Corazón de tamaño normal. Pericardio sin alteraciones. No se observa derrame pleural. No se observan adenopatías mediastínicas aumentadas de tamaño. Grandes vasos mediastínicos de calibre y trayecto normales. La aorta ascendente mide 36 mm y la descendente 27 mm. El tronco de la arteria pulmonar mide 25 mm. Imágenes redondeadas densas en la vesícula biliar. Esqueleto toráxico sin alteraciones.
Impresión: Nódulos pulmonares bilaterales estables. Enfisema pulmonar. Colelitiasis.